Informe de TC de tórax

Hallazgos:
Árbol traqueo-bronquial principal permeable. Pulmones sin imágenes de condensación. Dos nódulos sólidos de 2 y 3 mm en los segmentos anterior del LSD y medial del LM (imágenes 138 y 188) Nódulo calcificado de 3 mm en el segmento anterior del LSD (imagen 107). Algunas opacidades reticulares periféricas en la língula y segmentos basales posteriores de lóbulos inferiores, asociadas algunas bronquiolectasias aisladas. No se observa derrame pleural ni pericárdico. Pericardio anterior en contacto con la pared torácica por detrás de la esternotomía. Corazón levemente aumentado de tamaño a expensas de las aurículas. Prótesis valvular aórtica. Clips quirúrgicos y electrodos epicárdicos. Aorta elongada con dilatación su porción ascendente de hasta 45 mm y del arco aórtico con un calibre de hasta 39 mm. Resto de los grandes vasos mediastínicos de trayecto y calibre normales. Ateromatosis calcificada aortocoronaria y de troncos supraaórticos. No se observa linfonodos mediastínicos aumentados de tamaño. Esqueleto torácico sin lesiones destructivas ni infiltrativas evidentes. Alambres de esternotomía continuos.

Impresión diagnóstica:
Pequeños nódulos pulmonares derechos inespecíficos. Cardiomegalia. Prótesis valvular aórtica. Dilatación de la aorta ascendente. Ateromatosis aortocoronaria.